TOMOGRAFÍA COMPUTADA DE TÓRAX
ANTECEDENTES CLÍNICOS: Ca de colon etapa III.
HALLAZGOS: Árbol traqueo-bronquial principal permeable. No se observa focos de condensación ni nódulos sospechosos. Bandas atelectásica bibasales. Superficie pleural y pericárdica sin alteraciones. Corazón de tamaño normal. Grandes vasos mediastínicos de trayecto y calibre normal. El tronco de la arteria pulmonar mide 26 mm. No observo adenopatías mediastínicas. En el esqueleto torácico no se observa lesiones traumáticas ni destructivas. Reservorio de quimioterapia en la región pectoral derecha con extremo distal en vena cava superior. Nódulo tiroideo derecho de 12 mm.
IMPRESIÓN: No observo evidencia de diseminación pulmonar. Nódulo tiroideo derecho.